Hallazgos: Vía venosa yugular derecha con extremo en la unión cavo atrial. Silueta cardíaca de tamaño normal. No hay adenopatías hiliares ni mediastínicas. No hay alteración de la pleura, ni el pericardio. Vía aérea central permeable, de calibre normal. Opacidades peribronquiales agrupadas en segmento inferior de la língula, de relleno alveolar y en vidrio esmerilado, sin cavitaciones. al comparar con tomografía del 01/04/2019 a la opacidades descritas han progresado levemente, no hay nuevos focos parenquimatosos.
Impresión: Foco neumónico peribronquial de la língula que ha progresado levemente con respecto a tomografía reciente. No hay nuevo focos.